TC de tórax
Descripción de hallazgos: Vía aérea principal permeable. No se observaron focos de condensación. Nódulos adyacentes a la cisura menor, compatibles con linfonodos intrapulmonares. Opacidad nodular parcialmente definida de aproximadamente 7 mm en el segmento apicoposterior de lóbulo superior izquierdo (imagen 51). Área de vidrio esmerilado periférica en la língula. No se observa derrame pleural. Glándula tiroides heterogénea, con nódulos pequeños y calcificaciones. Grandes vasos mediastínicos de calibre conservado. Calcificaciones parietales aórticas y en troncos supraaórticos. Corazón de tamaño normal. Calcificaciones coronarias, en los velos de la válvula aórtica y en el anillo mitral, no se observa derrame pericárdico. Estructuras vasculares tortuosas periesofágicas. Nódulo sólido en el mediastino anterior de 20 x 11 mm. Adenopatías paracardíacas derechas de hasta 14 mm. Signos de daño hepático crónico con algunas colaterales venosas en hemiabdomen superior. Sin lesiones óseas de carácter agresivo.
Impresión diagnóstica: Opacidad nodular del lóbulo superior izquierdo, de naturaleza indeterminada. Foco de vidrio esmerilado lingular, inespecífico. Adenopatías paracardíacas derechas. Nódulo mediastínico anterior, que puede corresponder a timoma o a adenopatía. Ateromatosis aortocoronaria. Signos de daño hepático crónico, con hipertensión portal, con presencia de várices periesofágicas.